TC de tórax

Hallazgos:
Vía aérea principal permeable. No se observa focos de condensación. Tenues opacidades reticulares en vidrio esmerilado periféricas en lóbulo inferior derecho y en língula inferior, asociadas a aisladas bronquiolectasias por tracción. No se observa panal. En segmento basal lateral del lóbulo inferior derecho, se observa un nódulo de 5 mm de diámetro (imagen 231, serie 3), de 4 mm en el segmento anterior del lóbulo superior izquierdo (73), peribroncovascular de 5 mm en el segmento anterior del lóbulo superior derecho (127) y otro nódulo sólido peribroncovascular de 10 mm en el segmento basal lateral del lóbulo inferior derecho (imagen 193, serie 1). Otros nódulos con aspecto del linfonodos intrapulmonares (imágenes 125 y 178.). Leve enfisema paraseptal. Contornos pleurales y pericárdico conservados. Corazón de tamaño normal. Grandes vasos mediastínicos de calibre y trayecto conservado. Placas de ateroma calcificadas de los troncos supraaórticos. No se observa linfonodos mediastínicos ni hiliares mayores de 10 mm. Esqueleto torácico sin lesiones traumáticas ni agresivas evidentes. Pequeña hernia diafragmática posteromedial izquierda. Pequeño nódulo tiroideo izquierdo.

Impresión diagnóstica:
Nódulos pulmonares bilaterales de naturaleza indeterminada. Algunos cambios intersticiales bibasales leves, inespecíficos.